Tomografía computada de tórax
Hallazgos: Árbol traqueo-bronquial principal permeable. Pulmones adecuadamente insuflados, sin imágenes de condensación. Se observan 2 nódulos de densidad cálcica de hasta 5 mm en el segmento anterior del lóbulo superior izquierdo. Superficies pleurales y pericardio sin alteraciones. Corazón de tamaño normal. Grandes vasos mediastínicos de trayecto y calibre normales, con placas calcificadas aórticas, coronarias y en troncos supraaórticos. No se observan linfonodos mediastínicos aumentados de tamaño. Se observa un rasgo de fractura completo en el tercio distal de la clavícula derecha y posiblemente en su tercio proximal, con signos de compactación. Fractura en el 10 y 11 arco posterior derecho, en los arcos 4, 5 y 6 posteriores izquierdo y en los arcos 2, 3, 4, 5 y 6 anteriores izquierdos, algunas con signos de consolidación. Fractura compresiva del cuerpo vertebral de L1 con un fragmento desplazado al canal raquídeo, sin estenosis significativa. Acuñamiento anterior de los cuerpos vertebrales de D6, D7 y D11.
Impresión: Fractura compresiva del cuerpo vertebral de L1 con un fragmento desplazado al canal raquídeo. Fractura de la clavícula derecha. Fracturas costales múltiples. Enfermedad ateromatosa difusa.